Hallazgos: Vía aérea central permeable. No se identifican imágenes de condensación ni nódulos pulmonares de aspecto sospechoso. Superficies pleurales y pericardio sin alteraciones. Grandes vasos mediastínicos de calibre y trayecto conservados. Corazón de tamaño normal. No se identifican adenopatías mediastínicas hiliares ni axilares. Esqueleto torácico sin lesiones de aspecto destructivo evidentes.
Impresión: Examen sin evidencia de diseminación torácica de primario conocido.